Hallazgos:
Atelectasia parcial cicatricial del lóbulo superior derecho. Granuloma calcificado en este lóbulo y pequeño broncocele de 8 mm. Se observan pequeños nódulos en los siguientes lóbulos: · Lóbulo medio: cuatro nódulos de 3 mm. · Segmento anteromedial del LID: 2 mm. · Segmento superior del LII: 4 mm Granuloma calcificado en el lóbulo inferior izquierdo. Tráquea y bronquios permeables. Grandes vasos de calibre normal. Placas calcificadas en la aorta y las arterias coronarias. Linfonodos mediastínicos de tamaño normal.

Impresión diagnóstica:
Atelectasia cicatricial del lóbulo superior derecho. Pequeños nódulos pulmonares naturaleza indeterminada.